Descripción de hallazgos: Tráquea y bronquios principales permeables. Engrosamiento difuso de las paredes bronquiales. Secreciones en el lumen de la tráquea proximal. Engrosamientos pleuroparenquimatosos apicales bilaterales, mayor a izquierda, con algunas bronquiectasias y calcificaciones. No se observa focos de condensación. Opacidad nodular sólida apical en el lóbulo superior derecho de 10 mm (71). Otra opacidad similar en el mismo segmento bilobulada de 14 mm (89). Patrón de atenuación en mosaico pulmonar bilateral, con disminución de calibre de los vasos en las áreas hipodensas, especialmente en los lóbulos inferiores. Tenues focos de vidrio esmerilado peribroncovasculares en lóbulos inferiores y lóbulo medio. No se observa derrame pleural. Grandes vasos mediastínicos de calibre conservado. Densas calcificaciones en los velos de la válvula aórtica. Calcificaciones parietales aórticas y en troncos supraaórticos. Corazón de tamaño normal. Calcificaciones coronarias. No se observa derrame pericárdico. Muy pequeña hernia hiatal por deslizamiento. Linfonodos mediastínicos de tamaño normal. Linfonodos hiliares izquierdos de hasta 11 mm. Sin lesiones óseas de carácter agresivo.
Impresión diagnóstica: Cambios de aspecto secuelar tuberculoso en lóbulos superiores, mayor a izquierda. Opacidades nodulares focales de naturaleza indeterminada en el lóbulo superior derecho. Focos de vidrio esmerilado bilaterales, que pueden ser de origen inflamatorio. Probable bronquiolitis constrictiva. Ateromatosis aortocoronaria. Signos de valvulopatía aórtica. Pequeña hernia hiatal.